TC DE TÓRAX
DESCRIPCIÓN DE HALLAZGOS: Árbol traqueo-bronquial principal permeable. No se observa focos de condensación. Nódulos banales sólidos principalmente periféricos de hasta 4 mm en LSI (Imágenes 127 y 130(2) y en el LSD (Imágenes 94 y 133). Trazas de enfisema centrolobulillar. Derrame pleural laminar a derecha. Atelectasias segmentarias comprometiendo los segmentos basales en ambos lóbulos inferiores. Corazón de tamaño normal. Pericardio sin alteraciones. Grandes vasos mediastínicos de trayecto y calibre normales. Escasas placas ateromatosas calcificadas. No se observa linfonodos mediastínicos aumentados de tamaño. Esqueleto torácico sin evidencia de lesiones traumáticas ni destructivas. Catéter central izquierdo con extremo distal en vena cava superior. Aumento de densidad de las partes blandas de la región cervical inferior izquierda, sin colecciones líquidas.
IMPRESIÓN: Nódulos pulmonares sólidos, bilaterales, de naturaleza indeterminada, considerar origen inflamatorio-infeccioso. Ateromatosis aórtica. Atelectasias basales.